TOMOGRAFÍA COMPUTADA DE TÓRAX

HALLAZGOS:
Aorta torácica de calibre y trayecto conservados en todos sus segmentos, con placas ateromatosas calcificadas en aorta y sus ramas. Tronco de la arteria pulmonar de 22 mm de diámetro. Dilatación del VI. Stents coronarios. Pequeños linfonodos mediastínicos que no superan los 8 mm de diámetro menor. No se observa derrame pleural ni pericárdico. Árbol traqueo-bronquial principal permeable. Leve engrosamiento de la pared bronquial, de distribución difusa. Opacidades en vidrio esmerilado en los segmentos posteriores declives, más evidentes a derecha, que pueden corresponder a atelectasias por decúbito. Pequeña condensación de la base izquierda, que puede corresponder a un foco de relleno alveolar en resolución. No se observan nódulos sospechosos mayores de 3 mm. Enfisema pulmonar confluente, de predominio centrolobulillar, más evidente en ambos lóbulos superiores. Esqueleto torácico con leves cambios degenerativos, sin evidencias de lesiones destructivas.

IMPRESIÓN DIAGNÓSTICA:
Angio-TC de aorta sin evidencias de disección. Enfisema pulmonar de predominio centrolobulillar. Los focos de relleno alveolar han evolucionado a disminucion de tamano. Resto del estudio sin cambios significativos.